Hallazgos: Árbol tráqueo bronquial principal permeable. Atelectasias subsegmentarias bi basales mayor a derecha. No se observan focos de condensación ni nódulos mayores de 4 mm. Superficies pleurales y pericárdicas sin alteraciones. Corazón de tamaño normal. Grandes vasos mediastínicos de trayecto y calibre normales. Ateromatosis cálcica aorto coronaria y tronco supra aórtico. Tronco de la arteria pulmonar de calibre normal, mide hasta 23 mm de diámetro. Catéter venoso central yugular derecho con su extremo distal en aurícula derecha. No se observan linfonodos mediastínicos aumentados de tamaño. Esqueleto óseo torácico sin alteraciones infiltrativas ni traumáticas. Líquido peri hepático peri esplénico.
Impresión: Atelectasias subsegmentarias bi basales mayores a derecha. Ateromatosis cálcica aorto coronario y de troncos supraaórticos.